Tomografía computada de tórax
Hallazgos: Examen técnicamente adecuado, con buena opacificación de la arteria pulmonar y sus ramas. No se observan defectos de llene en el árbol arterial pulmonar compatibles con trombos. Tronco de la arteria pulmonar de 26 mm de diámetro. Cámaras cardiacas de tamaño conservado, con relación VD/VI < 1. Aorta severamente elongada con algunas placas ateromatosas calcificadas. Catéter venoso yugular izquierdo, con el extremo distal insinuado en la vena cava superior. Se identifica contenido de densidad líquida en algunos segmentos bronquiales del lóbulo inferior izquierdo, con atelectasia lobar asociada. Atelectasia parcial del lóbulo inferior derecho. En el segmento posterior del lóbulo superior derecho ha aparecido una lesión cavitada de paredes finas con un nódulo sólido central. además de algunos otros pequeños nódulos. Persisten pero de menor magnitud las áreas de vidrio esmerilado mal definidas en el pulmón derecho, de predominio en el lóbulo superior y medio derechos. Persiste sin cambios el severo enfisema centrolobulillar. Leve derrame pleural bilateral, de mayor cuantía a derecha. No se identifica neumotórax. Leve cantidad de líquido perihepático y periesplénico. El resto del estudio no muestra nuevos hallazgos de relevancia que consignar.
Impresión: Examen sin evidencias de tromboembolismo pulmonar. Atelectasia lobar inferior izquierda, posiblemente secundaria a contenido líquido en el bronquio principal ipsilateral. Imagen cavitada en lóbulo superior izquierdo, sugerente de un aspergiloma, considerar antecedentes clínicos y de laboratorio. Derrame pleural bilateral de leve cuantía, de mayor magnitud a derecha. Severo enfisema centrolobulillar.